TC DE TÓRAX
HALLAZGOS: Volúmenes pulmonares conservados, identificándose en ambos vértices pulmonares, discretas imágenes de aspecto cicatriciales. En el segmento ápico-posterior del lóbulo superior izquierdo, se observan algunas tenues opacidades en vidrio esmerilado, aisladas, no confluentes, sin identificarse focos de condensación, masas intraparenquimatosas ni áreas de bronquiectasias. Pequeño nódulo de 4 mm, en la periferia del segmento apical del lóbulo pulmonar inferior derecho, adyacente a la cisura mayor. Nódulo calcificado de 5 mm en segmento medial del lóbulo medio. Nódulo de 8 mm, paracisural derecho entre los lóbulos medio y superior, no calcificado. Escaso componente de enfisema centroacinar y paraseptal. El resto del parénquima no demuestra otras alteraciones significativas. Tráquea y bronquios fuentes de trayecto y calibre conservado. Corazón de tamaño conservado, con leve signos de hipertrofía ventricular izquierda. Aorta torácica de trayecto y calibre conservado, con algunas pequeñas finas placas ateromatosas calcificadas en el cayado aórtico. Se obtiene adecuada representación de la arteria pulmonar, ramas principales, segmentarias y sub segmentarias, no demostrándose defectos de llene endoluminales sugerentes de trombos. Tronco de arteria pulmonar de calibre normal, mide 26 mm de diámetro transverso. No hay signos de derrame pericárdico, derrame pleural ni neumotórax.
IMPRESIÓN DIAGNÓSTICA: Tenues áreas de opacidades en vidrio esmerilado en lóbulo pulmonar superior izquierdo, que impresionan corresponder a sangre en el espacio aéreo. Nódulos pulmonares de aspecto tomográficos indeterminados, que se sugieren controlar en 6 meses, en particular, el nódulo de mayor tamano.